Hallazgos:
Se logra adecuado contraste a nivel de arteria pulmonar y ramas segmentarias. No se observan defectos de llene sugerentes de trombos. Tronco arteria pulmonar de calibre normal, mide 24 mm a nivel de la bifurcación. Cámaras cardiacas de tamaño normal, sin desviación de septo y con relación VD/VI menor a 1. Grandes vasos mediastínicos de calibre normal. Leve ateromatosis del arco aórtico. Árbol tráqueo-bronquial principal permeable. Múltiples opacidades parcheadas panlobulares en vidrio esmerilado bilaterales, de predominio periférico, asociado a focos de condensación en el lóbulo superior derecho y en ambos lóbulos inferiores. Atelectasias subsegmentarias bibasales. Pequeños nódulos pulmonares en el lóbulo medio uno de 4 mm de diámetro (imagen 226) y otro calcificado de 3 mm de diámetro (imagen 224). Superficies pleurales y pericardio sin alteraciones. No se observa derrame pleural. No se observan linfonodos mediastínicos mayores a 10 mm. Ascenso hemidiafragmático derecho. Hígado con densidad difusamente disminuida, compatible con infiltración grasa.

Impresión:
Examen sin evidencias de tromboembolismo pulmonar. Hallazgos altamente sugerentes de neumonía COVID 19. Pequeño nódulo pulmonar en lóbulo medio de naturaleza indeterminada. Ateromatosis aórtica. Esteatosis hepática. Ascenso hemidiafragmático derecho.